TOMOGRAFÍA COMPUTADA DE TÓRAX

ANTECEDENTES CLÍNICOS:
Cáncer renal IV. Se compara con examen de mayo de 2015.

HALLAZGOS:
Vía aérea principal permeable. No se observa focos de condensación. Moderado enfisema pulmonar de predominio centrolobulillar. Nódulos pulmonares bilaterales calcificados sin cambios. No han aparecido nuevos nódulos. No se observa derrame pleural. Aumento de calibre del tronco arterial pulmonar hasta 32 mm. Calcificaciones parietales aórticas y de troncos supraaórticos. Dilatación sacular del aspecto lateral del arco aórtico. Corazón de tamaño conservado, con aumento de grosor de las paredes del VI. Calcificaciones coronarias y en planos valvulares mitral y aórtico. Linfonodos mediastínicos de tamaño normal, algunos calcificados. Hernia diafragmática posterior derecha con contenido adiposo. Nódulo hipodenso tiroideo derecho de 15 mm. Esqueleto torácico sin lesiones destructivas.

IMPRESIÓN:
Nódulos pulmonares bilaterales sin cambios. Enfisema pulmonar. Aumento de calibre del tronco arterial pulmonar. Hipertrofia ventricular izquierda. Ateromatosis aortocoronaria y de troncos supraaórticos.